TC de tórax

Hallazgos:
Se obtiene adecuada representación de la arteria pulmonar, ramas principales, segmentarias y subsegmentarias, no demostrándose defectos de llene de localización central, sugerentes de trombos. Tronco de la arteria pulmonar de calibre conservado, mide 24 mm diámetro transverso máximo. Corazón de tamaño normal, con relación VD / VI menor a 1. Aorta torácica de trayecto y calibre conservado. Traquea y bronquios fuentes de calibre normal, permeables. Tubo endotraqueal bien posicionado. Catéter venoso central yugular interno derecho, con extremo distal en aurícula derecha. No se observan adenopatías mediastínicas, hiliares ni axilares. Extensas condensaciones que comprometen en forma parcial ambos lóbulos superiores y en forma completa los lóbulos inferiores. El resto del parénquima pulmonar presenta numerosas opacidades en vidrio esmerilado de distribución difusa, parcheadas. No hay derrame pericárdico, pleural ni signos de neumotórax. Esófago con sonda nasoenteral.

Impresión:
Examen negativo para TEP agudo. Los hallazgos descritos a nivel pulmonar pudiesen estar en el conexto de un Sd Distress respiratorio.